Hallazgos:
Examen técnicamente adecuado, con buena opacificación de la arteria pulmonar y sus ramas. No se observan defectos de llene en el árbol arterial pulmonar compatibles con trombos. Tronco de la arteria pulmonar 25 mm de diámetro. Cámaras cardiacas de tamaño conservado, con relación VD/VI < 1. Aorta elongada con ateromatosis mixta parcialmente calcificada. Adenopatía mediastínica subcarinal y subaortica, de hasta 12 mm. No se observa derrame pleural ni pericárdico. Árbol traqueo-bronquial principal permeable. Banda parenquimatosa atelectásica con bronquiectasia cilíndrica en el segmento superior y basal posterior del lóbulo inferior derecho, que impresiona de aspecto cicatricial. No se observa imágenes de condensación, ni nódulos mayores 5 mm. Pequeño granuloma calcificado en el segmento superior del lóbulo inferior derecho. Esqueleto torácico sin evidencia de lesiones traumáticas ni destructivas. Clips quirúrgicos en lecho vesicular.

Impresión:
Examen sin evidencias de tromboembolismo pulmonar. Atelectasia subsegmentaria del lóbulo inferior derecho, que impresiona de aspecto cicatricial. Adenopatías mediastínicas subcarinales y subaórticas, de aspecto inespecífico Ateromatosis cálcica aórtica.